TC de tórax

Hallazgos:
Se obtiene contraste adecuado de la arteria pulmonar hasta ramas segmentarias. No se identifican defectos de llene sugerente de trombo. Tronco de la arteria pulmonar de calibre en rangos normales. Cámaras cardíacas de tamaño normal. No se observa desviación del septo interventricular. Derrame pericárdico de moderada cuantía. Derrame pleural derecho de moderada cuantía. Signos sugerentes de edema del intersticio axial y periférico. Adenopatías axilares bilaterales.

Impresión diagnóstica:
Sin evidencias de tromboembolía pulmonar. Derrame pericárdico de moderada cuantía. Signos sugerentes de edema del intersticio axial y periférico del pulmonar. Derrame pleural derecho. Adenopatías axilares.